Tomografía computada de tórax

Hallazgos:
Vía aérea principal permeable. No se observa focos de condensación. La imagen nodular del segmento basal lateral del lóbulo inferior izquierdo ya no es visible. No han aparecido nuevos nódulos. No se observa derrame pleural. Grandes vasos mediastínicos de trayecto y calibre conservados. Corazón de tamaño normal. Linfonodos mediastínicos de tamaño normal. Esqueleto óseo torácico sin lesiones destructivas.

Impresión:
Examen sin evidencias de diseminación secundaria.